Hallazgos: Vía aérea central principal permeable, con secreción traqueales y en bronquios segmentarios del lóbulo inferior izquierdo. Traqueotomía con tubo traqueal a 41 mm de la carina. Engrosamiento bronquial bilateral. Imagen lineal hipodensa sugerente de solución de continuidad de las paredes traqueal posterior y esofágica anterior de 3 mm de diámetro, ubicada a nivel del cuerpo vertebral dorsal T2 y del orificio de la traqueostomía, que aparentemente describe un trayecto hipodenso entre ambos lúmenes. Opacidades en vidrio esmerilado y bandas atelectásicas en las bases, de predominio en segmento basal posterior del LII, de significativa menor cuantía que estudio previo. Han aparecido algunos nódulos centrolobulillares en el segmento posterior del LSD y segmento lateral del LM. Superficies pleurales y pericardio sin alteraciones. Corazón de tamaño normal. Grandes vasos mediastínicos de calibre normal, permeables. Ateromatosis del arco aórtico y aorta descendente, con placas calcificadas marginales. No se observa linfonodos mediastínicos aumentados de tamaño. Nódulo mediastínico anterior de 10 mm, sin cambios significativos. Sonda enteral avanzada a yeyuno. Persisten imágenes de fracturas costales anteriores derechas, de aspecto antiguo. Signos de fractura por aplastamiento del cuerpo vertebral de L1.
Impresión: Imagen sugerente de solución de continuidad de las paredes traqueal posterior y esofágica anterior, con posible fístula traqueoesofágica. Reducción significativa de condensación y atelectasia de los lóbulos inferiores. Nódulos centrolobulillares del LM y LSD, que pueden estar en contexto inflamatorio-infeccioso. Ateromatosis aórtica. Fractura por aplastamiento del cuerpo vertebral de L1 y fracturas costales derechas de aspecto antiguo.